Informe de TC de tórax

Hallazgos:
Vía aérea principal permeable. No se observa focos de condensación, imágenes en vidrio esmerilado ni nódulos pulmonares de carácter sospechoso. Pequeño nódulo periférico sólido de 3 mm en el segmento medial del lóbulo medio, inespecífico. No se identifica derrame pleural ni neumotórax. Grandes vasos mediastínicos de calibre conservado. Corazón de tamaño normal, no se observa derrame pericárdico. No se identificaron adenopatías ni lesiones óseas de carácter agresivo o traumático. Disminución difusa de la densidad hepática.

Impresión:
Esteatosis hepática difusa.